TC DE TÓRAX

HALLAZGOS:
Árbol traqueo-bronquial principal permeable. No se observa focos de condensación ni nódulos sospechosos. Patrón reticular subpleural con gradiente ápico-basal asociado a bronquiectasias y bronquiolectasias por tracción. Leve opacidad en vidrio esmerilado en los lóbulos inferiores, sin cambios. Engrosamiento de septos interlobulillares bilaterales de contorno bien definido y lisos, en las regiones superiores e inferiores. Trazas de enfisema centrolobulillar. Suturas metálicas en el pulmón derecho, sin cambios. No se observa derrame pleural. Superficie pericárdica sin alteraciones. Corazón de tamaño normal, con ateromatosis cálcica coronaria. El tronco de la arteria pulmonar mide 34 mm, con relación arteria pulmonar/aorta mayor a 1. Resto de los grandes vasos mediastínicos de calibre conservado. Ateromatosis cálcica aórtica. Adenopatías mediastínicas paratraqueales de hasta 12 mm, reactivas. Leve dilatación esofágica. Catéter venoso central yugular derecho con extremo distal en aurícula derecha. Fractura de aspecto reciente del arco anterior de la quinta costilla derecha, levemente desplazada. Fracturas costales antiguas bilaterales. Cambios degenerativos de la columna dorsolumbar. No se observan lesiones óseas destructivas.

IMPRESIÓN DIAGNÓSTICA:
Signos de edema pulmonar intersticial Enfermedad pulmonar intersticial con elementos de fibrosis, y signos de leve progresión al comparar con estudios anteriores. Leve dilatación esofágica. Aumento de calibre de la arteria pulmonar, sospechoso de hipertensión pulmonar. Fractura de aspecto reciente del arco anterior de la quinta costilla derecha. Ateromatosis coronaria y aórtica.